TC de tórax
Hallazgos: Aumento de tamaño del foco de condensación y de las densidades centrolobulillares en el lóbulo superior derecho, lóbulo medio, lóbulo inferior izquierdo y segmento superior del lóbulo inferior derecho. Remisión parcial del foco de condensación que comprometida segmentos basales del lóbulo inferior derecho. Discreto aumento del derrame pleural derecho tráquea y bronquios principales permeables. Bronquiectasias y lesiones de aspecto residual en lóbulos superiores, sin cambios Cámaras cardíacas de tamaño dentro rangos normales. No se observa derrame pericárdico. No se observa linfonodos mediastínicos aumentada tamaño. Ateromatosis cálcica aórtica.
Impresión diagnóstica: Hallazgos compatibles con neumonía multifocal que ha aumentado con respecto a control previo.